Informe de TC de tórax

Descripción de hallazgos:
Tráquea y bronquios principales permeables. Se identifica varios nódulos calcificados en los segmentos apical del lóbulo superior derecho, apicoposterior del lóbulo superior izquierdo y segmento lateral del lóbulo inferior izquierdo de hasta 9 mm de diámetro. Además, se identifica dos nódulos no calciicados de 4 mm en los segmentos superiores de ambos lóbulos inferiores. No se observa focos de condensación en el parénquima pulmonar. No se identifica derrame pleural. Placa pleural calcificada a derecha. Múltiples calcificaciones parietales en aorta y ramas principales y arterias coronarias. Corazón de tamaño conservado. No se identifica derrame pericárdico. Linfonodos mediastínicos y perihiliares derechos aumentados en número y tamaño, llegando a medir hasta 11 mm de diámetro.

Impresión:
Nódulos pulmonares calcificados con el aspecto de granulomas. Nódulos pulmonares en segmentos superiores de lóbulos inferiores, de aspecto inespecífico. Adenopatías mediastínicas y perihiliares derechas. Ateromatosis cálcica de la aorta, ramas principales y arterias coronarias.